Tomografía computada de tórax

Descripción de hallazgos:
Árbol traqueo-bronquial principal permeable. No se observa imágenes de condensación ni nódulos sospechosos. No se observa derrame pleural ni pericárdico Corazón de tamaño normal. Calcificación del anillo mitral. Grandes vasos mediastínicos de trayecto y calibre conservados. Ateromatosis aórtica. No se observa linfonodos mediastínicos, hiliares ni supraclaviculares aumentados de tamaño. Linfonodo hiliar izquierdo parcialmente calcificado. Esqueleto torácico sin lesiones traumáticas ni infiltrativas. Pequeña hernia de Bochdalek derecha, con contenido adiposo.

Impresión:
Ateromatosis aórtica.